Informe de TC de tórax
Hallazgos: Árbol traqueo-bronquial principal permeable. Enfermedad pulmonar intersticial, caracterizada por patrón reticular bilateral con gradiente apico-basal asociado a bronquioectasias y bronquiolectasias por tracción y panalización. Se observan algunas opacidades en vidrio esmerilado bilaterales periféricos de predominio en los lóbulos superiores, en relación a las áreas de fibrosis. No se observa nódulos pulmonares sospechosos. Corazón de tamaño conservado, pericardio fino. Grandes vasos mediastínicos de trayecto conservado, Aorta ascendente mide 40 mm en el eje axial. Tronco arterial pulmonar de 34 mm. Ateromatosis cálcica en la raíz de la aorta, aorta abdominal, coronarias y vasos supra-aorticos Linfonodos mediastínicos paratraqueales superior, paratraqueal inferior bilaterales y subcarinal aumentados de tamaño, el mayor de ellos de hasta 11 mm en su eje menor. No se observan lesiones traumáticas ni infiltrativas en el esqueleto torácico Hernia hiatal por deslizamiento Nefrolitiasis izquierda, no obstructiva. Hernia diafragmática posterior derecha con contenido adiposo. HALLAZGOS: Enfermedad intersticial pulmonar con fibrosis, con patrón compatible con UIP. Opacidades en vidrio esmerilado bilateral que pueden ser de origen inflamatorio o corresponder a áreas de fibrosis. Dilatación del tronco arterial pulmonar sugerente de hipertensión pulmonar. Adenopatías mediastínicas. Ateromatosis cálcica aorto-coronaria y vasos supraaorticos. Hernia hiatal por deslizamiento Nefrolitiasis izquierda, no obstructiva.